Tomografía computada de tórax

Hallazgos:
Enfermedad pulmonar caracterizada por aumento de la densidad en vidrio esmerilado, retículo intralobulillar y focos de relleno alveolar, de distribución predominantemente basal en el eje cráneo caudal. En el plano axial el compromiso es predominantemente periférico en los tercios superior y peribroncovascular hacia las bases. En comparación con tomografía previa se aprecia discreta disminución de algunos focos de relleno alveolar periféricos en las bases, siendo reemplazados por un patrón perilobulillar. Estas alteraciones se asocian a bronquiectasias y bronquiolectasias por tracción, las que han aumentado con respecto a examen previo. No se observa derrame pleural ni neumotórax. Aorta, arteria pulmonar y vasos supraaórticos de calibre conservado. Algunos linfonodos paraaórticos, y paratraqueales, el mayor de ellos de 12 mm de diámetro mayor, sin variaciones Corazón de tamaño normal. Estenosis focal de la traquea proximal, alcanzando un diámetro de 1 cm aproximadamente, coincidiendo con la zona de la traqueostomía.

Impresión diagnóstica:
Enfermedad pulmonar difusa probablemente con sobreposición de varias entidades (focos de neumonia organizada, fibrosis, enfermedad de la vía aérea), todas ellas compatibles con su enfermedad de base.